Informe de TC de tórax
Hallazgos: Adecuado contraste de arteria pulmonar y ramas principales. No se observa defectos de llene sugerentes de trombos. El tronco de la arteria pulmonar, mide aproximadamente 29 mm. Relación VD - VI menor a I. Aorta torácica de calibre conservado, con placas de ateromas parcialmente calcificadas parietales. Linfonodos mediastínicos de tamaño normal. Leve cantidad de líquido pericárdico. Tráquea y bronquios fuentes permeables. Marcado ascenso del hemidiafragma derecho, lo que determina atelectasia del lóbulo medio y gran parte del lóbulo inferior derecho, además de compresión de la aurícula derecha. No se observa derrame pleural ni neumotórax. Dispositivo marcapaso en pared torácica anterior izquierda, con electrodos, con extremos en aurícula ventrículo derechos.
Impresión: Examen sin evidencias de trombo embolismo pulmonar. Ascenso del hemidiafragma derecho, sugerente de parálisis diafragmática, con atelectasia de lóbulo medio y lóbulo inferior derechos y compresión de auricula derecha. Ateromatosis cálcica aórtica.